Hallazgos: Se logra adecuado contraste a nivel de arteria pulmonar y ramas segmentarias. No se observan defectos de llene sugerentes de trombos. Arteria pulmonar a nivel de la bifurcación de calibre normal. Cámaras cardiacas de tamaño normal, sin desviación de septo y con relación VD/VI menor a 1. Árbol tráqueo-bronquial principal permeable. Grandes vasos mediastínicos de trayecto y calibre normal. No se observa focos de condensación. No se observa derrame pleural ni pericárdico. Linfonodos mediastínicos de tamaño normal.
Impresión diagnóstica: Examen negativo para tromboembolismo pulmonar.